TC de tórax

Hallazgos:
Examen técnicamente adecuado, con buena opacificación de la arteria pulmonar y sus ramas. Se identifica perdida de representación de ramas subsegmentarias de ambos lóbulos superiores, lóbulo medio, língula y de segmentos basales posterior y anteromedial izquierdos, posiblemente secundaria a la presencia de múltiples nódulos sólidos de aspecto neoplásico en todos los lóbulos pulmonares, algunos de morfologia redondeada y otros espiculados (A modo de ejemplo, un nódulo del segmento basal posterior ocluye una rama subsegmentaria, imagen 315, serie 1). Los dos nódulos de mayor tamaño miden 23 y 21 mm (imágenes 47 y 73, serie 2). También se identifica estenosis de ramas segmentaria anterior del LSD, lateral del lóbulo medio y en língula secundarias a conglomerados adenopáticos hiliares. Tronco de la arteria pulmonar de 22 mm de diámetro. Resto de los vasos mediastínicos de trayecto y calibre normal. Cámaras cardiacas de tamaño conservado, con relación VD/VI < 1 y sin desviación septal a izquierda. Además de los múltiples nódulos descritos se identifica un foco de condensación periférico en língula. Traquea y bronquios fuente permeables. Estenosis de bronquio lobar medio y lingular previo a la bifurcación con compromiso del segmento proximal de los bronquios segmentarios, secundario a conglomerados adenopáticos hiliares bilaterales de hasta 36 mm. Adenopatías mediastínicas subcarinales, de los ligamentos pulmonares, subaórtica y paratraqueales inferiores a izquierda, las de mayor tamaño de 18 mm. Adenopatía axilar derecha de 27 mm. Masa en cuadrantes externos de la mama derecha con marcadores metálicos in situ que mide 39 x 32 x 33 mm en sus ejes máximos. Lesión lítica de aspecto agresivo en quinto arco costal posterior derecho y compromiso difuso de la columna dorsal con lesiones mixtas de aspecto agresivo, con fractura patológica del tercer cuerpo vertebral. En el parénquima hepático se identifican al menos cinco lesiones hipodensas parcialmente caracterizables con aspecto de implantes secundarios, la de mayor tamaño en segmento VI

Impresión diagnóstica:
Pérdida de representación de ramas subsegmentarias en los territorios descritos, posiblemente secundaria a compresión extrínseca por nódulos sólidos pulmonares. El diagnóstico diferencial es con embolías tumorales. Masa mamaria derecha asociada a mútiples nódulos sólidos pulmonares, compromiso difuso del esqueleto axial y parénquima hepático de aspecto metastasico secundario. Foco de condensación en língula que podría ser de origen infeccioso o neoplásico. Conglomerados adenopáticos hiliares con estenosis secundaria de bronquios segmentarios y de algunas ramas segmentarias del arbol arterial pulmonar. Adenopatías mediastinicas bilaterales y axilar derecha.